Informe de TC de tórax
Hallazgos: Árbol tráqueo-bronquial principal permeable. Grandes vasos mediastínicos de trayecto y calibre normal. Pulmones bien insuflados, sin sombras de condensación. Persiste sin variaciones pequeño nódulo del LSD. No se observa linfonodos mediastínicos aumentados de tamaño. Corazón de tamaño normal. No se observa derrame pericárdico.´ Mediastino anterior ocupado por remanente tímico, sin variaciones con respecto a control previo.
Impresión: Pequeño nódulo del lóbulo superior derecho de aspecto benigno, sin cambios respecto a examen previo.